HALLAZGOS:
Árbol tráqueo bronquial principal permeable. No se observan imágenes de condensación. No se observan nódulos mayores a 4 mm. No se observa derrame pleural. Corazón de tamaño normal. Pericardio sin alteraciones. Grandes vasos mediastínicos de trayecto y calibre conservado. No se observan linfonodos mediastínicos mayores a 10 mm. No se identifican lesiones óseas traumáticas ni destructivas.

IMPRESIÓN:
Examen sin hallazgos de significado patológico.